TC de tórax
Descripción de hallazgos: Examen presenta artefacto de movimiento respiratorio. Árbol traqueo-bronquial principal permeable. Extensos focos de condensación y vidrio esmerilado bilaterales, con engrosamiento septal, constituyendo un patrón en “empedrado”, que afectan predominantemente las regiones posteriores de los lóbulos superiores e inferiores, mayor a derecha. Además hay un foco anterior en el segmento apical del lóbulo superior derecho. Leve enfisema pulmonar paraseptal. Superficies pleurales y pericardio sin alteraciones. Corazón de tamaño normal. Grandes vasos mediastínicos de trayecto y calibre normales. Adenopatías paracardiacas bilaterales de hasta 14 mm. Esqueleto torácico sin lesiones destructivas ni traumáticas. Dos catéteres venosos yugulares izquierdo y derecho con extremos distales en vena cava superior. Sonda enteral con extremo distal visible en estómago. Engrosamiento nodular omental peritoneal asociado a abundante ascitis. Masa de partes blandas que impresiona infiltrar al hígado y al riñón derecho.
Impresión: Neumonía multifocal, que puede ser de origen infeccioso. Adenopatías paracardíacas. Masa de partes blandas hepática y renal derecha. Signos de carcinomatosis peritoneal.